INFORME DE TC DE TÓRAX
DESCRIPCIÓN DE HALLAZGOS: Enfisema subcutaneo extenso bilateral. Adecuada opacificación del tronco de la arteria pulmonar, sus ramas principales, lobares y segmentarias, sin identificarse defectos de llenado sugerentes de troboembolismo pulmonar. Tronco de la arteria pulmonar de calibre dentro de límites normales. Corazón de tamaño normal, con adecuada relación entre las cámaras. Árbol tráqueo-bronquial principal permeable. Parénquima pulmonar con enfisema de carácter moderado a severo. Derrame pleural bilateral asociado a leve atelectasia pasiva de los segmentos basales de ambos lobulos inferiores. Línea venosa subclavia derecha en vena cava superior. Tubo endotraqueal a 4 cms de la carina. Sonda de alimentación enteral avanzada hasta estómago. Calcificación severa de las arterias coronarias y moderada del arco y la aorta descendente. Asas de alambre de esternotomía indemnes
IMPRESIÓN: Examen sin signos de tromboembolismo pulmonar